INFORME DE TC DE TÓRAX
DESCRIPCIÓN DE HALLAZGOS: Árbol traqueo-bronquial principal permeable. Enfisema centro acinar y paraseptal de predominio en lóbulos superiores, mayor a derecha. En el segmento basal posterior del lóbulo inferior derecho, se identifica una masa cavitada de 52 x 34 x 48 mm de diámetro transverso antero posterior y longitudinal respectivamente, de bordes espiculados, con núdulos satélides de hasta 6 mm y un pequeño nivel hidro aéreo en su interior, asociado a conglomerado de adenopatías mediastínicas con centro necrótico, pre traqueales, sub aórticos, subcarinales y perihiliares de hasta 50 mm de diámetro mayor. La masa descrita contacta la superficie pleural, sin evidente extensión costal. Bandas atelectásicas apicales bilaterales, de aspecto cicatricial. Superficies pleurales y pericardio sin alteraciones. Corazón de tamaño normal. Grandes vasos mediastínicos de trayecto y calibre normales. Esqueleto torácico sin lesiones traumáticas ni infiltrativas evidentes. Hígado disminuido de tamaño, de bordes romos y contorno nodular, con hipertrofia relativa del lóbulo izquierdo y caudado. Bazo aumentado de tamaño, mide hasta 14 cm de diámetro longitudinal. Vesícula biliar sobredistendida, con contenido denso y pared que impresiona difusamente engrosada en este estudio no dirigido.
IMPRESIÓN DIAGNÓSTICA: Masa cavitada pulmonar derecha con nódulos satélites, asociado a conglomerado de adenopatias mediastínicas con centro necrótico. Considerar proceso neoplásico. Enfisema pulmonar. Bandas atelectásicas apicales de aspecto cicatricial. Signos de daño hepático crónico e hipertensión portal caracterizados por esplenomegalia y signos de recanalización de las venas paraumbilicales. Engrosamiento parietal difuso vesicular, que impresiona en contexto de patología de base. Contenido denso vesicular que puede corresponder a litiasis. Correlacionar con antecedentes clínicos.